TC DE TÓRAX
HALLAZGOS: Vía aérea principal permeable. Persiste estenosis traqueal subglótica, con diámetro mínimo de 7 mm., sin variaciones. Signos de lobectomía superior izquierda (língula). Opacidades reticulares pulmonares bilaterales de distribución periférica, asociadas a bronquiolectasias por tracción, algunos focos de panalización y áreas de enfisema, sin variaciones significativas respecto a examen previo. Nódulo pulmonar subpleural en el segmento anterior del lóbulo superior derecho de 7 mm., se observa de mayor tamaño y bilobulado La opacidad nodular periférica del segmento superior del lóbulo inferior derecho ha aumentado levemente y se ha hecho más confluente. Pequeños nódulos pulmonares bilaterales menores de 4 mm. No se observa derrame pleural ni neumotórax. Aorta de calibre normal, con algunas placas de ateroma parietales parcialmente calcificadas. El tronco de la arteria pulmonar mide aproximadamente 34 mm. Corazón de tamaño conservado. Linfonodos mediastínicos levemente aumentados de tamaño.
IMPRESIÓN DIAGNÓSTICA: Opacidad nodular periférica del lóbulo inferior derecho y nódulo del lóbulo superior derecho de mayor tamaño. Se sugiere considerar evaluación histológica. Enfermedad pulmonar difusa con elementos de fibrosis estable. Estenosis traqueal subglótica sin cambios. Aumento de calibre de la arteria pulmonar.